Informe de TC de tórax
Hallazgos: Vía aérea central permeable. Engrosamiento difuso las paredes bronquiales. Algunas bronquiectasias cilíndricas en el lóbulo medio y fenómenos de impactación mucosa de la vía aérea distal. Moderado enfisema pulmonar centrolobulillar y paraseptal. Foco de relleno alveolar periférico en el segmento lateral del lóbulo medio. Opacidad nodular alargada en el segmento anterior del lóbulo superior derecho de 11 mm. Tenues densidades nodulares centrolobulillares bilaterales, mayores en los lóbulos superiores; en la língula, algunas se distribuyen con patrón "en árbol en brote". Nódulos pulmonares calcificados en lóbulo medio y lóbulos superiores, benignos. Tenues opacidades en vidrio esmerilado periféricas en el lóbulo inferior derecho. Atelectasia subsegmentaria basal posterior del lóbulo inferior izquierdo. No se observa derrame pleural. Pequeñas hernias diafragmáticas posteriores bilaterales con contenido adiposo. Grandes vasos mediastínicos permeables y de calibre conservado. Placas de ateroma hipodensas en la aorta descendente. Corazón de tamaño normal. No se observa derrame pericárdico. Linfonodos mediastínicos menores de 10 mm, algunos calcificados en la región paratraqueal inferior derecha. Glándula tiroides de aspecto nodular, heterogénea. Acuñamiento de cuerpos vertebrales T5 y T11. Hipercifosis dorsal. No se observa lesiones óseas infiltrativas.
Impresión diagnóstica: Pequeño foco de condensación del lóbulo medio. Bronquiectasias en lóbulo medio y signos inflamatorios bronquiales bilaterales. Moderado enfisema pulmonar. Ateromatosis aórtica. Acuñamientos vertebrales dorsales.